TOMOGRAFÍA COMPUTADA DE TÓRAX

HALLAZGOS:
Artefacto de movimiento respiratorio. Vía aérea principal permeable, con algunas secreciones en el lumen de la tráquea. Tubo traqueal con extremo a 46 mm de la carina. Han disminuido los focos de condensación y atelectasia previamente descritos en los lóbulos inferiores, persistiendo algunas áreas periféricas de relleno alveolar. Se han hecho evidente algunas bronquiectasias y bronquiolectasias por tracción en el lóbulo inferior derecho. Tenues opacidades reticulares periféricas en el lóbulo superior derecho, con escasas bronquiolectasias por tracción. Opacidades en vidrio esmerilado pulmonares bilaterales, de predominio peribroncovascular, de similar cuantía que en estudio previo. No se observa derrame pleural ni neumotórax. Grandes vasos mediastínicos de calibre y trayecto conservados, con placas de ateroma calcificadas parietales aórticas y en troncos supraaórticos. Catéter yugular derecho con extremo en vena cava superior. Corazón de tamaño normal. Calcificaciones en arterias coronarias. Linfonodos mediastínicos paratraqueales superiores e inferiores bilaterales, subaórticos, prevasculares, hiliares bilaterales y paracardíacos derechos aumentados de tamaño hasta 15 mm en la región paratraqueal inferior derecha, con leve disminución respecto a TC previa. Sonda enteral con extremo avanzado a abdomen.

IMPRESIÓN DIAGNÓSTICA:
Disminución de tamaño de los focos de condensación de los lóbulos inferiores. Opacidades en vidrio esmerilado pulmonares bilaterales sin cambios. Linfonodos mediastínicos e hiliares aumentados de tamaño, en disminución. Ateromatosis cálcica aórtica, troncos supraaóarticos y arterias coronarias.